Informe de TC de tórax
Descripción de hallazgos: Masa de aspecto neoplásico en el segmento posterior del lóbulo superior derecho, de aproximadamente a 10 cm de diámetro mayor, a 26 mm de la carina, con extensión al bronquio fuente derecho y ocupación por contenido de partes blandas de la tráquea a nivel carinal, se extiende hasta el borde pleural e impresiona no invadir la pared torácica. No se observa compromiso vascular de arteria pulmonar ni vena cava inferior. La vena pulmonar inferior derecha se observa disminuida de calibre. La pared del bronquio intermedio se observa engrosada. Múltiples adenopatías mediastínicas e hiliares. Múltiples nódulos pulmonares bilaterales, el mayor de ellos mide hasta 17 mm, ubicado en el segmento anterior del lóbulo superior derecho. Enfisema centrolobulillar bilateral de predominio de lóbulos superiores. Leve derrame pleural derecho. Grandes vasos mediastínicos de trayecto y calibre normal. Corazón de tamaño normal. Placas de ateroma calcificado aorto-coronarias. Lesión hipodensa de aspecto quistico en el tejido celular subcutáneo de la pared toraxica posterior derecha que mide 60 mm.
Impresión: Masa pulmonar de aspecto neoplásico con múltiples nódulos pulmonares bilaterales compatible con implantes secundarios. Adenopatías hiliares y mediastínicas. Enfisema centrolobulillar bilateral. Leve derrame pleural derecho. Placas de ateroma calcificado aorto-coronarias. Lesión quística del tejido celular subcutáneo de la pared toráxico posterior derecha.